Descripción de hallazgos: Árbol tráqueo-bronquial principal permeable. Desviación de la traquea a derecha secundaria a marcado aumento de tamaño del lóbulo tiroideo izquierdo que se extiende a mediastino superior en situación retro y paratraqueal. Presenta además múltiples imágenes nodulares y realce heterogéneo. La rama principal que alimenta la glándula nace de la arteria subclavia izquierda, rodea su borde lateral e inferior y se introduce en su polo inferior . Pulmones bien insuflados, sin imágenes de condensación. Algunos nódulos subpleurales de aspecto benigno. No se observa derrame pleural. Engrosamiento pleural a derecha de aspecto residual. Grandes vasos mediastínicos calibre normal. Aorta elongada con ateromatosis. No se observa linfonodos mediastínicos aumentados de tamaño. Corazón de tamaño normal. Hernia hiatal con fondo gástrico intratorácico. Tres lesión focales hipervasculares de 4, 7 y 8 mm en lóbulo hepático derecho. Cambios degenerativos en columna dorsal.
Impresión: Bocio multinodular intratorácico. Ateromatosis aórtica. Hernia hiatal con fondo gástrico intratorácico Incidentalmente se observa lesiones focales hepáticas hipervasculares.